INFORME DE TC DE TÓRAX

DESCRIPCIÓN DE HALLAZGOS:
Examen con buena opacificación de la arteria pulmonar y sus ramas principales. No se observan defectos de llene en el árbol arterial pulmonar compatibles con trombos. Tronco de la arteria pulmonar de 29 mm de diámetro. Cámaras cardiacas de tamaño conservado, con relación VD/VI < 1. Sin derrame pericárdico. Grandes vasos mediastínicos de calibre normal. Aorta torácica, con moderada ateromatosis mixta Incidentalmente en segmentos visibles de la aorta abdominal se observa una placa ulcerada con trombosis y calcificación parcial de su pared. Placas ateromatosas hipodensas en origen de tronco celíaco y en tercio proximal de la arteria mesentérica superior, que determinan estenosis posiblemente mayores al 70% del lumen vascular. Calcificaciones en vasos coronarios. No se observan linfonodos mediastínicos mayores de 10 mm. Tráquea y bronquios fuentes permeables. Algunas secreciones traqueales. Ascenso del hemidiafragma derecho. Atelectasias subsegmentarias en ambos lóbulos inferiores. Derrame pleural bilateral de cuantía leve, mayor a derecha. Enfisema pulmonar centroacinar confluente y moderado paraseptal. No se observan imágenes de condensación ni nódulos pulmonares sospechosos mayores de 5 mm. Esqueleto torácico sin lesiones infiltrativas evidentes. Elementos de osteosíntesis en húmero izquierdo. Cálculos calcificados vesiculares.

IMPRESIÓN:
Examen sin evidencias de tromboembolismo pulmonar. Enfisema pulmonar moderado. Leve derrame pleural bilateral. Ateromatosis aortocoronaria y de vasos supraaórticos, identificando una placa ulcerada parcialmente calcificada en segmento visible de la aorta abdominal y estenosis posiblemente significativas en origen de la arteria mesentérica superior y del tronco celíaco. Eventualmente evaluar con Angiotac. Colelitiasis.